Informe de TC de tórax

Hallazgos:
Vía aérea principal permeable. No se observa focos de condensación ni nódulos pulmonares sospechosos. Pequeños nódulos pulmonares sin cambios. Persiste el compromiso intersticial pulmonar bilateral con mínima fibrosis, de predominio superior, sin cambios significativos. No se observa derrame pleural. Superficie pleural lisa. Grandes vasos mediastínicos de calibre normal. Catéter yugular derecho con extremo distal en vena cava superior. Corazón de tamaño normal. Calcificaciones coronarias. No se observa derrame pericárdico. No se identifica adenopatías. Esqueleto torácico sin lesiones infiltrativas.

Impresión:
Examen sin cambios respecto a estudio previo.